INFORME DE TC DE TÓRAX
DESCRIPCIÓN DE HALLAZGOS: Tráquea y bronquios permeables, de calibre conservado. No se observan focos de condensación. Granuloma calcificado en el lóbulo inferior derecho. Opacidad nodular en el segmento basal posterior derecho, de aspecto benigno. Pequeño nódulo de 3 mm en el lóbulo inferior izquierdo (imagen 78). No se observa derrame pleural. Grandes vasos del mediastino de trayecto y calibre conservado. Corazón de tamaño normal. No se observan adenopatías hiliares o mediastínicas. No se identifican lesiones óseas agresivas. Aumento difuso del volumen tiroideo.
IMPRESIÓN: Pequeño nódulo pulmonar izquierdo de naturaleza indeterminada, posiblemente un hallazgo benigno.